TC DE TÓRAX

HALLAZGOS:
Examen con buena opacificación de la arteria pulmonar y sus ramas, presenta artefactos de movimiento. Dudoso defecto de llene de la rama arterial para el segmento basal posterior del lóbulo inferior derecho. Tronco de la arteria pulmonar de 33 mm de diámetro. Marcapasos en el subcutáneo del hemitórax superior izquierdo, con cable de electrodo continuo cuyo extremo distal se sitúa en el VD. Cardiomegalia con marcada dilatación de ambas aurículas, y relación VD/VI < 1. Aorta torácica de calibre en el límite máximo de la normalidad. Ateromatosis aortocoronaria. Dilatación de la vena cava inferior y de las venas suprahepáticas. No se observan linfonodos mediastínicos aumentados de tamaño. Leve derrame pericárdico y pleural izquierdo. Árbol traqueo-bronquial principal permeable. Pulmones hipoinsuflados, sin imágenes de condensación. Presencia de múltiples opacidades nodulares y parcheadas en vidrio esmerilado bilaterales, de predominio en el pulmón derecho. Esqueleto torácico sin lesiones infiltrativas evidentes. Acuñamiento del cuerpo vertebral L1 y pequeña hernia hiatal por deslizamiento sin cambios. Nódulo tiroideo derecho de 12 mm.

IMPRESIÓN:
Dudosa imagen de tromboembolismo pulmonar en el lóbulo inferior derecho, sin sobrecarga de corazón derecho. Signos de hipertensión pulmonar. Las opacidades en vidrio esmerilado de predominio en el pulmón derecho son inespecíficas. Puede corresponder a un cuadro inflamatorio-infeccioso. Correlacionar con la clínica. Leve derrame pericárdico y pleural izquierdo. Ateromatosis aortocoronaria. Pequeña hernia hiatal y acuñamiento del cuerpo vertebral de L1 sin cambios.